Informe de TC de tórax

Hallazgos:
Imagen adquirida en movimiento y espiración, que degrada su calidad. Pulmones hipoinsuflados. Vía aérea principal permeable. Engrosamiento de las paredes bronquiales en los lóbulos inferiores, con fenómenos de impactación mucosa periférica. Focos de condensación de los segmentos basales de ambos lóbulos inferiores, mayor a izquierda. Leve derrame pleural izquierdo y laminar derecho. Ha aparecido un pequeño nódulo sólido de 4 mm en el segmento lateral del lóbulo medio (imagen 75). El nódulo pulmonar subpleural del segmento medial del lóbulo medio no ha variado de tamaño (imagen 60). Corazón de tamaño normal. No se observa derrame pericárdico. Grandes vasos mediastínicos de calibre normal. Ateromatosis calcificada del arco aórtico. La arteria vertebral izquierda tiene origen en el arco aórtico. No se observan linfonodos mediastínicos o hiliares aumentados de tamaño. Gran hernia hiatal sin cambios respecto al estudio previo. En el estudio dirigido con ventana ósea se observa fractura con acuñamiento vertebral del cuerpo de T6 y T7, visibles en estudio previo. Disminución de altura del cuerpo vertebral T5. Secuela traumática del arco anterior cuarta y quinta costillas derechas. Fractura con signos de consolidación en evolución del tercer arco costal anterior derecho, presente en examen previo.

Impresión diagnóstica:
Fractura por aplastamiento del cuerpo vertebral T6 y T7 y fractura en consolidación del tercer arco costal anterior derecho. Focos de condensación bibasales, que pueden corresponder a focos de infarto - hemorragia pulmonar en evolución. Leve derrame pleural bilateral. Nódulo del lóbulo medio, inespecífico. Gran hernia hiatal sin cambios.